TOMOGRAFÍA COMPUTADA DE TÓRAX

HALLAZGOS:
En el parénquima pulmonar se observan múltiples pequeños nódulos distribuidos al azar, alguno de los cuales en la superficie pleural y la cisuras. Su aspecto es compatible con tuberculosis miliar. El ensanchamiento mediastínico visible en la radiografía corresponde a múltiples adenopatías, algunas de ellas confluentes con centro hipodenso y refuerzo periférico compatibles con adenopatías tuberculosas. Corazón de tamaño normal. No se observa derrame pleural.

IMPRESIÓN DIAGNÓSTICA:
Hallazgos tomográficos compatibles con tuberculosis miliar.